INFORME DE TC DE TÓRAX

DESCRIPCIÓN DE HALLAZGOS:
Catéter venoso central izquierdo con su extremo en vena cava superior. Tubo traqueal bien posicionado. Sonda enteral con su extremo hacia el abdomen. Árbol traqueo bronquial principal permeable. Condensación pulmonar de ambos lóbulos inferiores asociado a la presencia de derrame pleural bilateral de cuantía importante.. Se observan dos pequeñas imágenes de densidad metálica, la mayor de 6 mm en segmentos basales posteriores izquierdos, ya visibles en examen previo. Se observan también densidades en vidrio esmerilado de predominio central en ambos campos pulmonares. Pequeñas calcificaciones valvulares aórticas. Corazón aumentado de tamaño. No se observa derrame pericárdico. Aumento de calibre del tronco de la arteria pulmonar que mide aproximadamente 35 mm. Vasos mediastínicos de calibre normal. No se observan adenopatías mediastínicas.

IMPRESIÓN:
Focos de condensación pulmonar en ambas bases, asociado a derrame pleural bilateral. Opacidades en vidrio esmerilado bilaterales de distribución central ¿edema pulmonar?. Cardiomegalia. Signos de hipertensión pulmonar.